Informe de TC de tórax
Hallazgos: Adecuado contraste de la arteria pulmonar y sus ramas. No se observa defectos de llene sugerentes de trombos. Tronco arterial pulmonar de calibre normal. Corazón de tamaño normal. No se observa derrame pericárdico. Aorta torácica de calibre normal, permeable. Linfonodos mediastínicos de tamaño normal. No se observa derrame pleural. Vía aérea principal permeable. No se observa condensaciones ni nódulos sospechosos. Esqueleto torácico sin lesiones traumáticas ni infiltrativas.
Impresión: Sin evidencias de tromboembolismo pulmonar.